Informe de TC de tórax
Descripción de hallazgos: Se obtiene contraste adecuado de la arteria pulmonar y de sus ramas. El tronco de la arteria pulmonar mide 2.5 cm. de diámetro. No identifico defectos de llene sugerentes de trombos. Aorta alongada y tortuosa. Corazón levemente aumentado de tamaño Árbol tráqueo bronquial principal permeable. No observo linfonodos mediastínicos aumentados de tamaño. Pequeña hernia hiatal.
Impresión: Examen negativo para tromboembolismo pulmonar. Elongación aórtica. Pequeña hernia hiatal.